INFORME DE TC DE TÓRAX

HALLAZGOS:
Tráquea y bronquios principales permeables. Estructuras vasculares mediastínicas de trayecto y calibre normal. Numerosas adenopatías cervicales inferiores, mediastínicas e hiliares bilaterales. Han disminuido discretamente de tamaño con respecto a examen previo del 19.02.2014 Corazón de tamaño normal. Pericardio fino. Nódulo sólido de 4 m de diámetro en el lóbulo inferior derecho (imagen 181), sin cambios. Nódulo sub sólido mixto de 6 mm de diámetro en el segmento superior del inferior izquierdo (imagen 146), no visible en exámenes previos. Pequeños nódulos paracisurales bilaterales con aspecto de linfonodos intrapulmonares.

IMPRESIÓN DIAGNÓSTICA:
Discreta disminución de tamaño de las adenopatías mediastínicas e hiliares bilaterales. Pequeño nódulo mixto en el lóbulo inferior izquierdo que se sugiere controlar.